Informe de TC de tórax

Hallazgos:
Artefacto de movimiento respiratorio lo que limita la calidad de la imagen. Tronco de arteria pulmonar de calibre conservado y permeable, midiendo hasta 22 mm. Sus ramas derecha e izquierda presentan adecuado calibre y permeables hasta sus ramas segmentarias. Aorta y vasos supraaórticos de calibre conservado y permeables. Múltiples placas de ateromatosis cálcica no obstructivas. Cámaras cardíacas de tamaño normal. Tráquea y bronquios principales de calibre conservado y permeables. Parénquima pulmonar de adecuada transparencia, sin masas ni condensaciones. Nódulo de 6 mm en el segmento posterior del lóbulo superior derecho Placas calcificadas pleurales basales izquierdas, asociados a atelectasias lineales. No se observa derrame pleural ni neumotórax. Aumento de la cifosis dorsal, con discopatía degenerativa multisegmentaria.

Impresión diagnóstica:
Examen negativo para trombo-embolismo pulmonar actual. Placas calcificadas pleurales izquierdas. Nódulo pulmonar derecho de naturaleza indeterminada